Tomografía computada de tórax
Descripción de hallazgos: Árbol tráqueo-bronquial principal permeable. Condensación pulmonar de 57mm de diámetro mayor, en el segmento medial de la língula, con extensas áreas hipodensas de pared fina y regular en su interior, sugerentes de áreas necróticas y una cavitación en su aspecto superior de 20mm con nivel hidroaereo y paredes delgadas. La masa que se describe presenta compromiso del bronquio para el segmento lingular superior, el que se estrecha a nivel proximal, pero recupera calibre hacia distal, observándose además un nódulo de 7mm completamente calcificado adyacente al aspecto posterior de la masa. En el segmento lateral del LSD se identifican dos nódulos redondeados, uno de 4mm y otro de 4.5mm, este último presenta región radiolucida central y es de bordes más espiculados. Existe también un nódulo de 5mm en el segmento lateral del LII de 5mm. Engrosamiento bronquial bibasal, con impactación mucosa confluente. Opacidades reticulares bibasales que pueden estar en contexto de hipoventilación. Derrame pleural izquierdo leve. Grandes vasos mediastínicos de trayecto y calibre normal. Severa ateromatosis del arco aórtico y aórta descendente, con algunas placas calcificadas. Adenopatía subaortica de 10 mm. adenopatías calcificadas subcarinal e hiliares bilaterales. Corazón de tamaño aumentado. No se aprecia derrame pericárdico Espondilosis dorsal y aplastamiento de la plataforma superior del cuerpo vertebral T11, de aspecto degenerativo. No se identifican otras lesiones destructivas en el esqueleto torácico. Vía biliar intra y extrahepática dilatada, mide hasta 10mm en el colédoco, sin un factor obstructivo evidente por este método.
Impresión diagnóstica: Condensación lingular con áreas necróticas, cavitación periférica, derrame pleural ipsilateral y nódulos pulmonares bilaterales, asociado a adenopatías mediastínicas. Dadas las características considerar como primera posibilidad etiología infecciosa, como una micobacteria o agente anaerobio. No se puede descartar un origen neoplásico. Severa ateromatosis aórtica. Dilatación de la vía biliar intra y extrahepática sin un factor obstructivo evidente por este método.